INFORME DE TC DE TÓRAX

HALLAZGOS:
Aorta torácica de trayecto y calibre conservado. No se observan engrosamientos parietales concéntricos o lesiones periaórticas. La aorta ascendente mide 34 mm y la descendente 24 mm. Troncos supraaórticos permeables, de pared normal y calibre conservado. Arteria pulmonar de calibre normal, permeable, sin evidencia de trombos, estenosis o dilataciones. Corazón de tamaño normal. Linfonodos hiliares y mediastínicos de tamaño normal. Tráquea y bronquios permeables. Traqueocele derecho. No se observan focos de condensación o nódulos mayores de 5 mm. Finas bandas atelectásicas basales posteriores. Superficies pleurales normales.

IMPRESIÓN:
Examen sin hallazgos sugerentes de una vasculitis en el tórax.